Tomografía computada de tórax
Hallazgos: Árbol traqueo-bronquial principal permeable. Pulmones adecuadamente insuflados, presentan disminución de la atenuación entregada por presencia de enfisema moderado centrolobulillar de predominio en lóbulos superiores, y opacidades lineales periféricas, de limitada extensión y sin panalización. No se identifican focos de condensación ni nódulos sospechosos. Opacidad nodular mal delimitada en el lóbulo medio (imagen 176) posiblemente inflamatoria. Superficies pleurales y pericardio sin alteraciones. Corazón de tamaño normal. Ateromatosis coronaria. Grandes vasos mediastínicos de trayecto y calibre normales. Ateromatosis del cayado y vasos supraaórticos. Pequeña placa hipodensa parcialmente calcificada en la aorta descendente. No se observa linfonodos mediastínicos comentados de tamaño. Esqueleto torácico sin lesiones infiltrativas, cambios degenerativos de la columna dorsal.
Impresión: Leve enfisema asociado a alteración pulmonar intersticial de limitada extensión, probablemente vinculados al hábito tabáquico. No se demostró evidencia de diseminación torácica de primario conocido. Ateromatosis aórtica y coronaria.